Tomografía computada de tórax
Hallazgos: Vía aérea principal permeable. No se observa focos de condensación. Persisten las opacidades reticulares pulmonares bilaterales de predominio periférico y con gradiente cráneo caudal, asociadas a bronquiectasias por tracción y el patrón de atenuación en mosaico pulmonar bilateral, sin variaciones significativa en cuantidad ni distribución. No ha aparecido panalización. Algunas densidades nodulares bilaterales menores de 5 mm. Leve derrame pleural derecho con leve condensación periférica y atelectasia en el lóbulo inferior. Material quirúrgico en la periferia del pulmón derecho. Grandes vasos mediastínicos de trayecto y calibre conservados, con algunas placas de ateroma calcificadas parietales aórticas. Corazón de tamaño conservado. Dispositivo marcapasos con electródos en aurícula y ventrículo derechos. Linfonodos mediastínicos e hiliares de tamaño normal. Fracturas de aspecto antiguo de arcos costales anteriores derechos. Aumento difuso de tamaño de la glándula tiroides.
Impresión: Enfermedad pulmonar difusa con fibrosis, sin variaciones significativas respecto a estudio previo. Leve derrame pleural derecho no presente en estudio anterior. Leve ateromatosis cálcica aórtica.